TOMOGRAFÍA COMPUTADA DE TÓRAX

DESCRIPCIÓN DE HALLAZGOS:
Árbol traqueobronquial permeable. Atelectasia de lóbulo medio sin cambios significativos. Masa pulmonar heterogénea de bordes espiculados en lóbulo medio de aproximadamente 28 mm, sin cambios morfológicos ni de tamaño respecto a estudio previo, ocluye el bronquio segmentario lateral. opacidad focal aplanada en vidrio esmerilado de 9 mm en el segmento basal posterior del lóbulo inferior derecho, que impresiona como atelectasia (imagen 205). Enfisema paraseptal leve y centrolobulillar moderado sin cambios respecto al estudio previo, asociado a opacidad mal delimitada y difusa de esmerilado de predominio basal. Superficies pleurales y pericardio sin alteraciones. Grandes vasos mediastínicos de calibre conservado. Aumento de tamaño de cavidades derechas del corazón. No se observan ganglios hiliares y mediastínicos mayores de 10 mm. No se observan lesiones óseas destructivas en el esqueleto torácico

IMPRESIÓN DIAGNÓSTICA:
Masa pulmonar sin cambios respecto estudio previo. Enfisema pulmonar asociado a signos de neumonía descamativa, sin cambios. esto sin variación.